Descripción de hallazgos:
Aorta y arteria pulmonar de calibre normal. No observo adenopatías sospechosas en el mediastino ni en los hilios pulmonares, ganglios densamente calcificados en ubicación para-traqueal inferior derecha y otros de menor tamaño subcarinales. Linfonodo pre-vascular por delante de la aorta ascendente, de 5 mm. Pulmones adecuadamente insuflados, sin compromiso micronodular, atelectasia plana de aspecto cicatricial en el segmento anterior del lóbulo superior derecho. Nódulo de 4 mm. subpleural en el segmento anterior del lóbulo superior izquierdo. Leve dilatación cilíndrica de bronquios basales del lóbulo inferior derecho. Extensos cambios degenerativos de la columna dorsal.

Impresión:
Atelectasia cicatricial y ganglio calcificado en relación al lóbulo superior derecho, con aspecto de enfermedad granulomatosa antigua. Pequeño nódulo pulmonar de aspecto indeterminado posiblemente un linfonodo. Leves bronquiectasias de lóbulo inferior derecho. Cambios degenerativos de la columna dorsal.